TC de tórax

Hallazgos:
Árbol tráqueo-bronquial principal permeable. No se observa imágenes de condensación. No se observa derrame pleural. Corazón de tamaño normal. Grandes vasos mediastínicos de calibre normal. Arteria subclavia derecha aberrante como variante anatómica. No se observa linfonodos mediastínicos aumentados de tamaño. Aumento de volumen de las partes blandas superficiales de la región cervical inferior izquierda.

Impresión:
Cambios de aspecto inflamatorio de las partes blandas de la región cervical inferior izquierda. TC de tórax sin hallazgos significativos.